INFORME DE TC DE TÓRAX
DESCRIPCIÓN DE HALLAZGOS: En tercio medio del esófago torácico se observa una masa sólida con realce heterogéneo de aproximadamente 47 x 33 x 59 mm en sus diámetros transverso, anteroposterior y longitudinal respectivamente, localizada a nivel de T7- T9, la cual ocupa y estenosa el lumen e impresiona comprometer el tejido adiposo adyacente. Esta lesión contacta el pericardio posterior y el aspecto anterior de la aorta descendente, identificando pequeños vasos arteriales dependientes de la aorta torácica y de arterias intercostales que irrigan la lesión. Asocia la presencia de adenopatías periesofágicas adyacentes. Árbol traqueo-bronquial principal permeable, con leve engrosamiento de las paredes bronquiales. No se identifican imágenes de condensación ni nódulos pulmonares sospechosos. Opacidad nodular de 3 mm en relación a la cisura izquierda (imagen 156), que impresiona corresponder a un linfonodo intrapulmonar. Bandas atelectásicas bibasales. Escasas opacidades reticulares en zonas dependientes posiblemente por decúbito. Algunos quistes pulmonares bilaterales, con uno de mayor tamaño en base pulmonar izquierda de 17 mm. Superficies pleurales y pericardio sin alteraciones. Pequeño defecto diafragmático posterior (Bochdalek) derecho con contenido adiposo. Grandes vasos mediastínicos de trayecto y calibre normales. Ateromatosis cálcica aórtica. Linfonodos mediastínicos de hasta 10 mm prevascular, paratraqueales superior e inferior derechos. Corazón de tamaño normal. Calcificaciones en vasos coronarios. Esqueleto torácico sin lesiones de aspecto infiltrativo ni destructivo evidentes. Osteopenia difusa y cambios degenerativos en columna dorsal. Pequeña hernia hiatal por deslizamiento. Nódulo tiroideo derecho de hasta 8 mm.
IMPRESIÓN DIAGNÓSTICA: Masa esofágica de aspecto neoplásico maligno. Asocia la presencia de adenopatías periesofágicas y mediastínicas. Ateromatosis aortocoronaria. Quistes pulmonares bilaterales. Hernia hiatal. Nódulo tiroideo derecho.